Antecedentes:
Post operado de anastomosis gastroyeyunal, metástasis hepática, tumor duodenal. No se cuenta con tomografías previas.

Descripción de hallazgos:
Vía aérea principal permeable. Engrosamiento difuso de las paredes bronquiales, especialmente en el lóbulo inferior derecho, con algunas impactaciones mucosas de la vía aérea distal. No se observa focos de condensación ni nódulos pulmonares mayores a 5 mm. Algunas atelectasias basales derechas. Enfisema pulmonar leve centrolobulillar. Leve derrame pleural izquierdo y laminar a derecha. Grandes vasos mediastínicos permeables y de calibre conservado. Placas de ateroma hipodensas parietales en la aorta. Corazón de de tamaño conservado. Calcificaciones en el plano valvular aórtico. No se observa derrame pericárdico. No se observa linfonodos mediastínicos mayores de 10 mm. Tiroides heterogénea, con pequeños nódulos hipodensos bilaterales. Sonda enteral avanzada a abdomen. No se observa lesiones óseas destructivas en el esqueleto torácico.

Impresión:
Leve derrame pleural izquierdo y laminar derecho. Leve enfisema pulmonar. Ateromatosis aórtica.